Informe de TC de tórax

Hallazgos:
Tráquea y bronquios principales permeables. En las regiones apicales de los lóbulos superiores se observan opacidades alveolares con calcificaciones, asociadas a bronquiectasias y bronquiolectasias por tracción, fenómenos de impactación mucosa y disminución de volumen, mayor a izquierda, de aspecto cicatricial. No se identifican condensaciones. En el segmento basal lateral del lóbulo inferior derecho se identifica un nódulo sólido de 5 mm. En el segmento superior del lóbulo inferior izquierdo se identifica un nódulo sólido, con una cavitación central, que mide 6 mm. Nódulos de hasta 3 mm en el lóbulo superior derecho y segmento basal posterior del lóbulo inferior izquierdo. Opacidades nodulares en el segmento basal lateral izquierdo periféricas de hasta 6 mm. Superficies pleurales lisas. Corazón de tamaño normal. Pericardio sin alteraciones. Grandes vasos mediastínicos de calibre conservado, permeables. La arteria vertebral izquierda nace directamente del arco aórtico. El tronco de la arteria pulmonar mide 23 mm. No se identifican linfonodos aumentados de tamaño. Linfonodos hiliares izquierdos de hasta 7 mm, inespecíficos. No se identifican lesiones òseas destructivas. Pequeña hernia hiatal por deslizamiento. Linfonodos perigástricos de hasta 7 mm, inespecíficos.

Impresión:
Cambios de aspecto residual en lóbulos superiores. Nódulos y opacidades nodulares pulmonares bilaterales de naturaleza indeterminada, uno de ellos cavitado en el lóbulo inferior izquierdo.